Hallazgos: Vía aérea central permeable. Condensación que compromete gran parte del lóbulo inferior izquierdo, asociada a signos de disminución de volumen, de mayor de tamaño que en estudio previo. Han aparecido varios nódulos pulmonares sólidos izquierdo, el de mayor tamaño subpleural de aproximadamente 11 mm en el segmento ápico posterior del lóbulo superior. Opacidades reticulares periféricas en el pulmón derecho asociado a algunas bronquiolectasias por tracción en los lóbulos inferiores. Mínimo enfisema centro lobulillar. Derrame pleural izquierdo moderado. Engrosamientos pleurales nodulares. No se observa neumotórax. Grandes vasos mediastínicos de calibre conservado, con placas de ateroma parcialmente calcificadas parietales aórticas. Corazón de tamaño conservado. Calcificaciones en arterias coronarias. Linfonodos mediastínicos menores de 10 mm. Pequeños linfonodos hiliares bilaterales de hasta 6 mm. Fracturas costales derechas de aspecto antiguo. Acentuados cambios degenerativos de columna dorsal, con disminución de altura de la plataforma superior de algunos cuerpos vertebrales dorsales inferiores.
Impresión diagnóstica: Condensación del lóbulo inferior izquierdo de aspecto neoplásico. Nódulos pulmonares bilaterales sugerentes de implantes secundarios. Moderado derrame pleural izquierdo con engrosamientos nodulares posiblemente metástasis.. Ateromatosis cálcica aórtica de arterias coronarias.